Informe de TC de tórax
Hallazgos: Árbol tráqueo bronquial principal permeable. Pequeño traqueocele póstero-lateral derecho. No se observa focos de condensación. Tenues opacidades en vidrio esmerilado en los lóbulos superiores, lóbulo medio y en menor magnitud lóbulo inferior derecho, asociado algunas bandas atelectásicas subsegmentarias. No se identifica nódulos pulmonares mayores de 6 mm. Superficies pleurales y pericardio sin alteraciones. Corazón de tamaño normal. Grandes vasos mediastínicos de calibre y trayecto habituales. Ateromatosis cálcica aórtica. No se observa linfonodos mediastínicos aumentados de tamaño. Esqueleto torácico sin lesiones infiltrativas. Nódulo hipodenso tiroideo izquierdo.
Impresión: Tenues opacidades en vidrio esmerilado bilaterales, con mayor probabilidad residuales de su proceso inflamatorio previo. Ateromatosis aórtica. Nódulo tiroideo.